Hallazgos:
Vía aérea principal permeable. Engrosamiento bilateral de las paredes bronquiales, especialmente en los lóbulos inferiores, con fenómenos de impactación mucosa de la vía aérea periférica. No se observa focos de condensación. Densidades micronodulares centrolobulillares y en vidrio esmerilado de predominio central en el lóbulo superior derecho y en segmento medial del lóbulo medio. Atelectasias subsegmentarias bibasales. Opacidad nodular alargada con una pequeña calcificación excéntrica en el segmento apical del lóbulo superior derecho (imagen 26) asociada a discreta retracción del parénquima adyacente. Nódulo pulmonar calcificado de 3 mm en el lóbulo superior izquierdo, benigno. No se observa derrame pleural. Grandes vasos del mediastino de trayecto y calibre conservados. Corazón de tamaño normal. Calcificaciones coronarias. Linfonodos mediastínicos menores de 10 mm. Imágenes nodulares hipodensas hepáticas en el segmento II de hasta 17 mm, posiblemente quistes. Alteración difusa de la densidad ósea del esqueleto torácico, con predominio de áreas de osteolisis y acuñamiento de cuerpos vertebrales dorsales medios e inferiores, que impresionan en el contexto del diagnóstico de referencia.

Impresión:
Signos inflamatorios bronquiales bilaterales, mayores a derecha. Opacidad nodular en el lóbulo superior derecho de naturaleza indeterminada, pudiera ser de origen residual. Ateromatosis coronaria.